TC DE TÓRAX

HALLAZGOS:
Leve artefacto de movimiento respiratorio. Vía aérea principal permeable. Leve engrosamiento bronquial. Adecuado contraste de arteria pulmonar y ramas principales. No se observa defectos de llene sugerentes de trombos. Tronco de la arteria pulmonar de calibre normal. Corazón de tamaño normal, con una relación VD-VI menor a 1. Pequeña dilatación del septum interauricular hacia la derecha, sugerente de aneurisma. Aorta torácica de calibre normal, con escasas placas de ateroma parcialmente calcificadas. Linfonodos mediastínicos de tamaño normal. No se observan focos de condensación. No se observa derrame pleural ni neumotórax. Colelitiasis.

IMPRESIÓN:
Examen sin evidencia de tromboembolismo pulmonar. Ateromatosis cálcica aórtica leve.